INFORME DE TC DE TÓRAX

DESCRIPCIÓN DE HALLAZGOS:
Árbol traqueobronquial permeable. Pulmones adecuadamente insuflados, sin imágenes de condensación. Los pequeños nódulos pulmonares entre 2 y 3 mm (imágenes 52, 81, 122 y 222) no han variado respecto al estudio previo. No han aparecido nuevos nódulos pulmonares. Superficie pleural y pericárdico sin alteraciones. Grandes vasos mediastínicos de calibre y trayecto conservado. Corazón de tamaño normal. No se observan linfonodos mediastínicos aumentados de tamaño. Esqueleto torácico sin lesiones destructivas.

IMPRESIÓN:
Pequeños nódulos pulmonares, estables.